TC de tórax

Descripción de hallazgos:
Vía aérea principal permeable. Persiste opacidad pulmonar plana en el segmento posterior del lóbulo superior derecho de aproximadamente 15 mm, sin variaciones significativas respecto a examen previo. Opacidad redondeada en la periferia de la língula sin variaciones, probablemente atelectásica. Atelectasias subsegmentarias del lóbulo inferior izquierdo. Nódulos de 2 mm en segmento anterior del lóbulo superior derecho y paracisural en segmento lateral del lóbulo medio, estables en tamaño. No se observa derrame pleural ni neumotórax. Grandes vasos mediastínicos de trayecto y calibre normales. Corazón de tamaño normal. Calcificaciones en arterias coronarias. Linfonodos mediastínicos e hiliares de tamaño normal. Catéter venoso subclavio derecho con extremo insinuado en aurícula derecha.

Impresión:
Opacidad pulmonar del lóbulo superior derecho estable en tamaño respecto a exámenes previos, probablemente de naturaleza benigna. Pequeña atelectasia redonda lingular y atelectasias subsegmentarias del lóbulo inferior izquierdo sin cambios. Pequeños nódulos pulmonares derechos estables en tamaño. Ateromatosis cálcica de arterias coronarias.